TC DE TÓRAX

HALLAZGOS:
Aorta torácica de calibre normal. No se identifica disección, hematoma mural ni placas ulceradas. Tronco de la arteria pulmonar de 22 mm. No se identifican defectos de llene compatible con trombos. Corazón de tamaño normal. Sin derrame pericárdico. No se identifican adenopatías mediastínicas. Pulmones adecuadamente insuflados. No se identifican focos de condensación ni nódulos de aspecto sospechoso. No se observa derrame pleural ni neumotórax. Esqueleto torácico sin lesiones óseas de aspecto agresivo. Secuela de fractura del doceavo arco costal posterior izquierdo. Engrosamiento parietal focal del fondo vesicular de 5 mm.

IMPRESIÓN:
Sin evidencia de síndrome aórtico agudo. Secuela de fractura del doceavo arco costal posterior izquierdo. Engrosamiento focal del fondo vesicular con aspecto de adenomiomatosis.